Informe de TC de tórax

Hallazgos:
Examen limitado por artefacto de movimiento. Arbol tráqueo bronquial principal permeable con algunas secreciones en el tercio medio y distal de la tráquea. Tubo de traqueostomía con extremo distal a 6 cm de la carina. Resolución casi completa del foco de condensación del lóbulo inferior derecho y de los signos inflamatorios bronquiales del lóbulo superior y lóbulo medio, identificándose algunas opacidades de relleno alveolar y bandas atelectásicas residuales. Foco de condensación en el lóbulo inferior izquierdo de mayor cuantía respecto del examen previo. Tenues densidades centrolobulillares en el lóbulo superior izquierdo. Derrame pleural laminar derecho. Corazón de tamaño normal. Pericardio sin alteraciones. Grandes vasos mediastínicos de trayecto y calibre conservado. Ateromatosis cálcica aórtica y troncos supraaórticos. Catéter venoso central subclavio izquierdo con extremo distal en la vena innominada. No se identifica linfonodos mediastínicos mayores de 10 mm. Sonda enteral con extremo distal en cavidad gástrica. Tornillos de osteosíntesis en columna cervical inferior.

Impresión:
Control de neumonía con foco de condensación en el LII de mayor cuantía respecto de examen previo y resolución casi completa de los focos de condensación pulmonares derechos. Derrame pleural laminar derecho. Resto del examen sin cambios significativos para consignar.